Informe de TC de tórax

Hallazgos:
Examen técnicamente adecuado con suficiente nivel de contraste a nivel de tronco arterial pulmonar. No se observa defectos de llene compatibles con trombos en el tronco de la arteria pulmonar ni en sus principales ramas. Corazón de tamaño normal. Relación VD/VI menor a 1. No se observa derrame pericárdico. Grandes vasos mediastínicos de de trayecto y calibre conservado. El tronco arterial pulmonar mide 27 mm. Ateromatosis aorta coronaria calcificada. No se observa derrame pleural. Árbol traqueo-bronquial principal permeable. Leve retículo subpleural del basal derecho. Leve enfisema centrolobulillar de predominio en los ápices. Cicatriz residual en el ápice pulmonar izquierdo. Nódulo de 7 mm en el segmento superior de lóbulo inferior derecho. No se observa linfonodos mediastínicos media de 10 mm de diámetro menor. No se observan lesiones óseas traumáticas ni destructivas evidentes. Hernia hiatal por deslizamiento. Colelitiasis. Lesiones de aspecto quístico renales bilaterales.

Impresión:
Examen sin evidencia de trombo embolismo pulmonar. Leve enfisema centrolobulillar de predominio en los ápices. Leve retículo subpleural del basal derecho. Nódulo de 7 mm en el segmento superior de lóbulo inferior derecho, indeterminado. Hernia hiatal por deslizamiento. Colelitiasis. Lesiones de aspecto quístico renales bilaterales.